Informe de TC de tórax
Hallazgos: Vía aérea principal permeable. No se observa focos de condensación. Pequeños nódulos pulmonares bilaterales, el de mayor tamaño se ubica en el segmento basal posteror del lóbulo inferior derecho y mide 5 mm. Superficies pleurales y pericárdicas sin alteraciones. Corazón de tamaño normal. Grandes vasos mediastínicos de calibre y trayecto conservado. No se observa linfonodos mediastínicos mayores de 10 mm de diámetro menor. No se observa lesiones traumáticas ni destructivas evidentes.
Impresión diagnóstica: Pequeños nódulos pulmonares bilaterales de naturaleza indeterminada.